Informe de TC de tórax
Hallazgos: Árbol traqueo-bronquial principal permeable. Pulmones sin imágenes de condensación. Pequeños nódulos pulmonares derechos, sin cambios (imágenes 86,121, 192). No se identifica derrame pleural ni pericárdico. Corazón de tamaño normal. Grandes vasos mediastínicos de calibre y trayecto normales. Linfonodo paraesofágico izquierdo de mayor tamaño respecto a estudio previo, actualmente mide 15 mm (antes 12 mm), presenta centro hipodenso. Esqueleto torácico sin lesiones traumáticas ni infiltrativas evidentes.
Impresión: Leve aumento de tamaño de adenopatía paraesofágica izquierda. Nódulos pulmonares derechos, sin cambios.